Informe de TC de tórax
Antecedentes: Obs. EPOC. Diabetes.
Hallazgos: Tráquea con morfología en vaina de sable. Secreciones traqueobronquiales aisladas. Moderado enfisema paraseptal y centrolobulillar de predominio en ambos lóbulos superiores. Discreto retículo periférico subpleural bibasal mayor a derecha con elementos de fibrosis en el lóbulo medio. No se identifican áreas de condensación. Pequeños nódulos pulmonares algunos calcificados no mayores de 3 mm bilaterales. Linfonodo cisural izquierdo. No se identifica derrame pleural. Corazón de tamaño y configuración normal. Pequeñas calcificaciones en arterias coronarias. Arteria pulmonar de calibre normal. Aorta de calibre trayecto normales, con múltiples placas de ateroma parcialmente calcificadas en las paredes, algunas de bordes irregulares. Troncos vasculares supraaórticos permeables, con importante ateromatosis cálcica en origen de subclavia izquierda en este estudio no dirigido. No se identifican adenopatías en mediastino. Fracturas costales derechas con signos de consolidación en evolución. Dilatación de la vía biliar intrahepática en el lóbulo izquierdo. Quiste cortical simple renal derecho
Impresión diagnóstica: Moderado enfisema pulmonar bilateral. Leve fibrosis basal en el lóbulo medio. Ateromatosis aortocoronaria. Estenosis de arteria subclavia izquierda. Dilatación de la vía biliar intrahepática en lóbulo izquierdo que se sugiere evaluar dirigidamente.